TC de tórax
Antecedentes clínicos de tumor parotídeo izquierdo en etapificación. Hallazgos. Tráquea y bronquios de calibre normal, permeables. No se identifican lesiones nodulares pulmonares ni áreas de condensación. No hay evidencias de derrame pleural. Corazón de tamaño normal. Arteria pulmonar de calibre conservado. Aorta de calibre y trayecto normales, con placas de ateroma mixtas en el cayado y en origen de arteria subclavia izquierda, no obstructiva. No se identifican adenopatías en mediastino. No se identifican lesiones óseas destructivas. Leves cambios degenerativos de la columna dorsal. En el segmento todo 4 B se identifica área de mayor realce en cuña de 24 mm asociado a un nódulo denso, no caracterizable en presente estudio. Calcificación en la pared libre en cuerpo vesicular de 3 mm.
Impresión: Examen sin evidencias de diseminación en el tórax.